Tomografía computada de tórax

Hallazgos:
Árbol traqueobronquial principal permeable. Engrosamiento difuso de las paredes bronquiales. Pequeños nódulos centrolobulillares en vidrio esmerilado en los segmentos basales de ambos lóbulos inferiores, mayor a derecha. No se observan focos de condensación ni nódulos pulmonares de aspecto sospechoso. Trazas de enfisema centrolobulillar. Bandas atelectásicas en el lóbulo medio. No se identifica derrame pleural ni neumotórax. Grandes con vasos mediastínicos de calibre normal. Tronco de la arteria pulmonar de calibre normal, mide 22 mm. Corazón de tamaño normal. No identifico derrame pericárdico. No observo linfonodos mediastínicos aumentado de tamaño. Fractura aguda del sexto arco costal izquierdo en su aspecto anterior, no desplazada. No se observa lesiones óseas de aspecto agresivo. Disminución de altura anterior del sexto cuerpo vertebral dorsal. Nódulos suprarrenales bilaterales, el mayor a izquierda de 22 mm, con densidad espontánea de -22 UH, compatibles con adenomas.

Impresión diagnóstica:
Nódulos centrolobulillares en vidrio esmerilado en lóbulos inferiores, de aspecto inflamatorio. Fractura no desplazada de aspecto reciente costal izquierda. Acuñamiento de cuerpo vertebral dorsal medio.